Informe de TC de tórax
Descripción de hallazgos: Árbol traqueo-bronquial principal permeable. Pulmones sin imágenes de condensación. Atelectasias cicatriciales en los segmentos apical y posterior del LSD, superior del LID, apicoposterior del LSI, lingular superior, superior y basal anteromedial del LII, con bronquiectasias y calcificaciones gruesas. Bronquiectasias bilaterales cilíndricas y quísticas, algunas con impactación mucosa en el lóbulo medio. Nódulos calcificados bilaterales de distribución aleatoria, algunos de morfología alargada que impresionan en el trayecto de estructuras bronquiales, que puede corresponder broncoceles. Opacidad en mosaico difuso, con menor número de estructuras vasculares en las áreas hipodensas. No se observa nódulos sospechosos. Superficies pleurales y pericardio sin alteraciones. Corazón de tamaño normal. Aumento de calibre de la arteria pulmonar hasta 31 mm. Calcificaciones parietales en el arco aórtico y en la aorta descendente. No se observan linfonodos mediastínicos aumentados de tamaño. Algunos linfonodos hiliares y mediastínicos calcificados. Esqueleto torácico sin lesiones traumáticas ni infiltrativas evidentes. Calcificación mamaria derecha. Hígado aumentado de tamaño, con prominencia del lóbulo caudado y bordes romos. Aerobilia.
Impresión: Atelectasias cicatriciales bilaterales, de aspecto secuelar tuberculoso y algunos signos de bronquiolitis constrictiva. Leve dilatación del tronco arterial pulmonar. Ateromatosis aórtica. Signos de daño hepático crónico.